TOMOGRAFÍA COMPUTADA DE TÓRAX

ANTECEDENTES:
Hepatocarcinoma. Control. Se compara con tomografía de enero de 2017.

HALLAZGOS:
Tráquea y bronquios permeables. Los nódulos pulmonares visualizados en estudio previo no presentan cambios. El mayor de ellos ubicado en el segmento basal anterior del lóbulo inferior derecho, mide 15 mm. No han aparecido otros nódulos. No se observan focos de condensación ni derrame pleural. Aorta torácica y arteria pulmonar de calibre conservado. Placas de ateroma en la pared aórtica y arterias coronarias. Corazón de tamaño normal. No se observan adenopatías hiliares o mediastínicas. Linfonodos calcificados. Hernia hiatal. Estructura ósea sin lesiones destructivas. Hernia de diafragmática posterior derecha con contenido adiposo.

IMPRESIÓN DIAGNÓSTICA:
Nódulos pulmonares sin cambios al comparar con estudio previo.